Informe de TC de tórax
Hallazgos: Campo pulmonar derecho de menor tamaño. Se identifica engrosamiento pleural derecho concéntrico y nodular que compromete su porción parietal torácica, mediastínica y diafragmática. Opacidad mal definida y de bordes irregulares perihiliar derecha que contacta el engrosamiento pleural antes descrito y determina estenosis parcial de bronquios segmentarios, en los segmentos anterior y posterior de LSD, lóbulo medio y lóbulo inferior derecho. El resto del árbol bronquial principal se encuentra permeable. Numerosos nódulos pulmonares de aspecto sólido centrolobulillares y peribroncovasculares en el campo pulmonar izquierdo, de hasta 8 mm en el segmento lingular inferior ( Imagen 145) Engrosamiento intersticial septal en el lóbulo superior derecho. Moderado derrame pleural derecho loculado, con mínimo neumotorax. Leve derrame pericárdico. Corazón de tamaño normal. Adenopatías paratraqueales superiores, inferiores e hiliares derechas y subcarinales, de hasta 12 mm Grandes vasos mediastínicos de trayecto y calibre normales. Ateromatosis calcificada aórtica, en arterias coronarias y plano valvular aórtico No se identifican lesiones óseas torácicas destructivas
Impresión: Engrosamiento pleural derecho de aspecto neoplásico, que se asocia a moderado hidroneumotorax loculado y a campo pulmonar ipsilateral de menor tamaño. Masa mal definida perihiliar derecha que determina estenosis parcial de bronquios segmentarios. Engrosamiento intersticial septal en el lóbulo superior derecho, sugerente de linfangitis carcinomatosa. Adenopatías mediastínicas paratraqueales e hiliares derechas y subcarinales. Nódulos pulmonares izquierdos, que sugieran diseminación metastásica contralateral como posibilidad diagnóstica. Leve derrame pericárdico.